TC de tórax
Descripción de hallazgos: Árbol traqueo-bronquial principal permeable. Impactaciones mucosas en la vía aérea periférica de los lóbulos inferiores, mayor a izquierda. Bandas atelectásicas basales bilaterales y lingular inferior. Pequeño foco de relleno alveolar periférico basal lateral en el lóbulo inferior izquierdo y tenue vidrio esmerilado peribroncovascular en el mismo lóbulo. No se observa derrame pleural ni nuemotórax. Pequeño nódulo de 3 mm en el segmento apicoposterior del lóbulo superior izquierdo (imagen 46). No se observa nódulos mayores de 4 mm. Corazón de tamaño normal. No se observa derrame pericárdico. Grandes vasos mediastínicos sin alteraciones. No se observa linfonodos hiliares ni mediastínicos aumentados de tamaño. Esqueleto torácico sin alteraciones.
Impresión diagnóstica: Los hallazgos descritos en el lóbulo inferior izquierdo sugieren etiología inflamatoria - infecciosa. Pequeño nódulo de lóbulo superior izquierdo de naturaleza indeterminada.